INFORME DE TC DE TÓRAX

HALLAZGOS:
Árbol tráqueo-bronquial principal permeable. Pulmones bien insuflados, sin imágenes de condensación . Dos nódulos sólidos de 5 mm en el lobulo inferior izquierdo (imagen 205) Superficies pleurales y pericardio sin alteraciones. Corazón de tamaño normal. Grandes vasos mediastínicos de trayecto y calibre normal. Calcificaciones parietales aórticas y de vasos supraórticos. No se observa linfonodos mediastínicos aumentados de tamaño. Esqueléto torácico sin lesiones traumáticas ni destructivas evidentes.

IMPRESIÓN:
Pequeños nodulos pulmonares de naturaleza indeterminada. Ateromatosis aórtica y de vasos supraaorticos.